Informe de TC de tórax

Descripción de hallazgos:
Reservorio de quimioterapia en región pectoral derecha, con extremo distal en vena cava superior. Tráquea y bronquios principales permeables. No se observan focos de condensación ni nódulos pulmonares sospechosos. Bandas atelectásicas bibasales, que han disminuido respecto al estudio previo. Superficies pleurales y pericardio sin alteraciones. Corazón de tamaño normal. Grandes vasos mediastínicos de trayecto y calibre normal. No se observa linfonodos mediastínicos mayores de 10 mm. Linfonodo paracardíaco derecho de 4 mm, sin cambios. Esqueleto torácico sin alteraciones agresivas evidentes. Nódulo hipodenso en el lóbulo tiroideo izquierdo, sin cambios.

Impresión:
Estudio torácico sin evidencia de diseminación de primario conocido.